TC de tórax
Hallazgos: Examen técnicamente adecuado, con buena opacificación de la arteria pulmonar y sus ramas. No se observan defectos de llene en el árbol arterial pulmonar compatibles con trombos. Tronco de la arteria pulmonar de 21 mm de diámetro. Cámaras cardíacas de tamaño conservado, VD/VI menor a 1 Grandes vasos mediastínicos de calibre y trayecto conservado. No se observan linfonodos mediastínicos aumentados de tamaño. Tráquea y bronquios principales permeables. Opacidad de relleno alveolar en el segmento posterior del lóbulo superior derecho. Atelectasia de los segmentos basales de ambos lóbulos inferiores. Pequeña atelectasia en el segmento superior del lóbulo inferior derecho. Pequeña opacidad en vidrio esmerilado de 11 mm en segmento apicoposterior de lóbulo superior izquierdo, inespecífica. No se observan nódulos pulmonares Derrame pleural bilateral leve a izquierda, moderado a derecha. Esqueleto torácico sin lesiones óseas traumáticas ni destructivas evidentes. Catéter venoso central yugular derecho con extremo distal en vena cava superior. Sonda esofágica con extremo distal en estómago.
Impresión: Examen sin evidencia de tromboembolismo pulmonar. Opacidad de relleno alveolar en el lóbulo superior derecho. Atelectasia de los segmentos basales de ambos lóbulos inferiores. Derrame pleural bilateral.